Informe de TC de tórax
Hallazgos: Árbol tráqueo-bronquial principal permeable. Grandes vasos mediastínicos de trayecto y calibre normal. Placas de ateroma calcificadas aorticas. Opacidades en banda bibasales de aspecto atelectasico. Fenómenos de hipo ventilación bibasales, mayor a derecha. Pulmones bien insuflados, sin imágenes de condensación. Algunos nódulos calcificados menores a 5 mm en lóbulo medio. No se observa derrame pleural. No se observa linfonodos mediastínicos aumentados de tamaño. Corazón de tamaño normal. Cambios degenerativos de columna dorsal.
Impresión: Examen sin evidencia de diseminación intratoracica.